Hallazgos:
Árbol traqueo-bronquial principal permeable. Marcada elevación del hemidiafragma derecho. Pulmones sin imágenes de condensación ni nódulos sospechosos. Atelectasias subsegmentarias basales derechas. Superficies pleurales y pericardio sin alteraciones. No se observa derrame. Corazón de tamaño normal. Grandes vasos mediastínicos de trayecto y calibre normales. Adenopatía prevascular hipodensa de 14 mm de diámetro menor, anterior a la vena cava superior. Linfonodo paratraqueal superior derecho de 10 mm. No se observa adenopatías hiliares ni axilares. Esqueleto torácico sin lesiones. Tejido tímico en mediastino anterior, aumentado de tamaño posiblemente por hiperplasia.

Impresión:
Adenopatía mediastínica prevascular hipodensa, inespecífica.